Informe de TC de tórax

Hallazgos:
Leve artefacto de movimiento, lo que degrada la calidad de la imagen. Aorta torácica de trayecto y calibre normales, con extensas placas de ateroma parcialmente calcificadas. No se observa imágenes parietales espontáneamente hiperdensas ni sugerentes de flap de disección. Adecuado contraste de arteria pulmonar y ramas principales. No se observa defectos de llene sugerentes de tromboembolismo pulmonar. A nivel del tronco la arteria pulmonar mide 23 mm. No se observan linfonodos mediastínicos aumentados de tamaño. Algunos linfonodos mediastínicos derechos calcificados. Vía aérea central permeable. Pulmones adecuadamente insuflados, sin imágenes de condensación. Enfisema pulmonar de predominio centroacinar mayor en los lóbulos superiores. No se observa derrame pleural ni neumotórax. Nódulo tiroideo izquierdo heterogéneo que mide aproximadamente 16 mm. Corazón de tamaño normal, con una relación ventrículo derecho-ventrículo izquierdo menor de uno. Fracturas costales izquierdas antiguas.

Impresión diagnóstica:
Examen sin evidencias de tromboembolismo pulmonar. Enfisema pulmonar. Ateromatosis cálcica aórtica. Nódulo tiroideo izquierdo.